TC de tórax

Hallazgos:
Cáncer de colon en estudio. No se cuenta con exámenes previos. Hallazgos. Vía aérea principal permeable. No se observa focos de condensación ni nódulos pulmonares. Grandes vasos mediastínicos permeables. Tronco de la arteria pulmonar dilatado, mide 31 mm. Corazón de tamaño normal, leve derrame pericárdico. No se observaron adenopatías ni derrame pleural. Sin lesiones óseas de carácter agresivo. Leve aumento de tamaño difuso de la glándula tiroides, con pequeñas imágenes hipodensas bilaterales.

Impresión diagnóstica:
Leve dilatación del tronco arteria pulmonar. Leve derrame pericárdico. Bocio.